TC de tórax

Antecedentes clínicos:
Síndrome linfoproliferativo en estudio.

Descripción de hallazgos:
Tráquea y bronquios permeables. No se observan focos de condensación o nódulos mayores de 3 mm. Vidrio esmerilado bilateral con patrón en mosaico que se acentúa en la espiración, de predominio basal. No se observa retículo, bronquiectasias por tracción. Nuevo panalización. No se observan derrame pleural. Aorta torácica de trayecto y calibre conservado. Arteria pulmonar de calibre normal. Corazón de tamaño normal. No se observan adenopatías hiliares o mediastínicas. Linfonodos cervicales inferiores y axilares normales. Ruptura ósea sin lesiones destructivas o infiltrativas. Importante esplenomegalia.

Impresión:
Patrón en vidrio esmerilado como hallazgo incidental que plantea una enfermedad intersticial, posiblemente por hipersensibilidad. No se observan otros hallazgos en el tórax